Tomografía computada de tórax

Hallazgos:
Artefacto de movimiento respiratorio. Tráquea y bronquios principales permeables. Estenosis del bronquio lobar para el lóbulo inferior izquierdo a nivel del hilio. Múltiples focos de relleno alveolar en ambos campos pulmonares, comprometiendo lóbulo superior izquierdo, ambos lóbulos inferiores, sin evidencias de cavitación, con broncograma aéreo en dichas lesiones. Bronquiectasias cilíndricas de lóbulo medio y língula con atelectasias subsegmentarias asociadas. Derrame pleural izquierdo laminar. Corazón aumentado de tamaño. Aorta torácica de calibre dentro de límites normales con calcificación fina en la pared. Arteria pulmonar de calibre conservado. Adenopatías mediastínicas en ubicación paratraqueal, subaórtica e hilio pulmonar izquierdo, estas últimas impresionan y determinan estenosis bronquial ya descrita. Las imágenes de abdomen superior muestran glándulas suprarrenales de aspecto normal. No se demostró lesiones óseas. Placa pleural parcialmente calcificada izquierda.

Impresión:
Patrón de relleno alveolar multifocal asociado a adenopatías mediastínicas e hiliares, plantea como primera posibilidad diagnóstica una neumonía multifocal, no pudiendo descartar una enfermedad neoplásica, se sugiere controlar idealmente con estudio contrastado. Cardiomegalia.